Informe de TC de tórax
Antecedentes clínicos de Ca de ovario tratado con quimioterapia en respuesta completa. Se dispone de radiografía previa del 8 de mayo del 2018 para comparar. Hallazgos. Tráquea y bronquios de calibre normal, permeables. Persisten nódulos calcificados en lóbulo superior izquierdo y en lóbulo inferior ipsilateral de 3 y 4 mm respectivamente, que no han variado de tamaño respecto del control tomográfico previo, de carácter benigno. No se han agregado lesiones nodulares pulmonares ni áreas de condensación. Superficies pleurales normales. Corazón de tamaño normal. Arteria pulmonar de calibre conservado. Aorta de calibre y trayecto normales, con placas de ateroma calcificadas en las paredes. Vena cava superior y troncos vasculares de calibres normales. Catéter venoso yugular derecho y subclavia izquierda con extremo distal en vena cava superior. No se han agregado adenopatías mediastínicas ni axilares. Persiste nódulo tiroideo izquierdo de 14 mm. No se han agregado lesiones óseas destructivas.
Impresión diagnóstica: Control Ca de ovárico. Examen sin evidencias de compromiso metastásico por su enfermedad de base. Nódulos benignos estables en pulmón izquierdo. Nódulo tiroideo izquierdo, sin cambios.